Hallazgos: Se logra adecuado contraste a nivel de arteria pulmonar y ramas segmentarias. No se observan defectos de llene sugerentes de trombos. Arteria pulmonar a nivel de la bifurcación de calibre normal. Cámaras cardiacas de tamaño normal, sin desviación de septo y con relación VD/VI menor a 1. Árbol tráqueo-bronquial principal permeable. Aorta toracica de calibre normal, sin alteraciones parietales. Grandes vasos mediastínicos de trayecto y calibre normal. En el parénquima pulmonar persisten imágenes del compromiso intersticial caracterizado por áreas de aumento de densidad en vidrio esmerilado de distribución parchada, retículo intralobulillar de distribución central y periférica, asociado a bronquiolectasias por tracción, observándose mayor compromiso de las bases que en examen previo, con areas de panal de abeja a izquierda. No se observan nódulos ni focos de consolidación pulmonar. Superficies pleurales normales. Adenopatia paratraqueal derecha de 12 mm.
Impresión diagnóstica: Enfermedad pulmonar intersticial fibrosa de patron no UIP, con mayor compromiso respecto a control previo.